Tomografía computada de tórax
Hallazgos: Adecuada opacificación de la arteria pulmonar . Arteria pulmonar de calibre conservado. Defectos de llene parciales sugerentes de trombos en ambas ramas principales, en rama interlobar derecha, rama segmentaria superior posterior derecha, ramas lobar superior e inferior izquierdas y ramas segmentarias basales bilateral. Relación VD / VI menor a 1. Árbol tráqueo-bronquial principal permeable. Grandes vasos mediastínicos de trayecto y calibre normal. Pulmones bien insuflados, sin nódulos, enfisema centrolobulillar y paraseptal en lobulo superior derecho, con tenue opacidad periférica en vidrio esmerilado. Espacio aéreo quistico redondeado de 12 mm en segmento apicoposterior izquierdo. Nódulo sólido de 6 mm en segmento superior de LII. No se observa derrame pleural. Linfonodos aumentados de tamaño hiliares bilaterales, subcarinal y paratraqueales.
Impresión diagnóstica: Tromboembolismo pulmonar masivo bilateral, sin signos de sobrecarga ventricular. Enfisema pulmonar. Nodulo pulmonar de caracteristicas inespecificas. Se sugiere controlar. Adenopatías hiliares y mediastínicas.